TC DE TÓRAX
HALLAZGOS: Árbol traqueobronquial principal permeable. Pulmones adecuadamente insuflados, sin imágenes de condensación. Se observan pequeños nódulos sólidos bilaterales, todos menores a 3 mm, inespecíficos. Superficies pleurales y pericardio sin alteraciones. Corazón de tamaño normal. Grandes vasos mediastínicos de calibre y trayecto normales. No se observan linfonodos mediastinicos aumentados de tamaño. Incidentalmente se aprecia nódulo sólido en la mama izquierda, que impresiona estar de menor tamaño que en examen previo, actualmente mide 21 mm. Numerosas lesiones óseas metastásicas. Gran parte de ellas han evolucionado hacia lesiones escleróticas.
IMPRESIÓN DIAGNÓSTICA: Nodulo mamario izquierdo de menor tamaño que en examen previo. Multiples nodulos solidos pulmonares, todos menores a 3 mm, inespecificos. Metástasis óseas.